Descripción de hallazgos: Árbol traqueo bronquial principal permeable. Pulmones adecuadamente insuflados. No observo imágenes de condensación. Pequeño nódulo de 4 mm en el segmento basal lateral del lóbulo inferior derecho (imagen 99). Otros pequeños nódulos menores de 4 mm que impresionan corresponder a fenómenos impactación mucosa de la vía aérea distal. imágenes aisladas de enfisema centrolobulillar bilaterales. No observo engrosamiento pleural ni derrame. Grandes vasos mediastínicos de trayecto y calibre normales. Placas ateromatosas de predominio hipodenso en aorta y troncos supraaórticos, con superficie ulcerada en el tronco arterial braquiocefálico y en el arco aórtico. Corazón de tamaño normal. No observo linfonodos mediastínicos ni hiliares aumentados de tamaño. Esqueleto torácico sin evidencias de lesión ósea traumática ni destructiva. Espondilosis dorsal múltisegmentaria.
Impresión: Pequeño nódulo pulmonar derecho, de naturaleza indeterminada. Ateromatosis aórtica y de troncos supraaórticos, con placas ulceradas en arco aórtico y tronco braquiocefálico.